INFORME DE TC DE TÓRAX
DESCRIPCIÓN DE HALLAZGOS: Arbol traqueo-bronquial principal permeable. No se observan focos de condensación ni nódulos sospechosos. Opacidades reticulares periféricas mayores hacia las bases con bronquiectasias y bronquioloectasias por tracción. Superficies pleurales y pericardio sin alteraciones. Corazón de tamaño normal. Calcificaciones en el plano de la mitral. Calcificaciones parietales de arco aórtico, aorta descendente, troncos supraaórticos y arterias coronarias. Linfonodos mediastínicos paratraqueales y aortopulmonares de hasta 7 mm. Aumento de tamaño difuso de la glándula tiroides. Nefrolitiasis bilateral. Imágenes de aspecto quístico renales de hasta 24 mm. Cambios degenerativos en columna dorsal y articulaciones gleno-humerales.
IMPRESIÓN DIAGNÓSTICA: Enfermedad pulmonar difusa con elementos de fibrosis, con patrón de posible UIP. Ateromatosis aortocoronaria. Bocio difuso. Nefrolitiasis bilateral.